Informe de TC de tórax
Descripción de hallazgos: Árbol traqueo-bronquial principal permeable. Parénquima pulmonar sin imágenes de condensación ni nódulos mayores a 3 mm. Nódulo de 2 mm en segmento posterior del LSD, que impresiona corresponder a impactación mucosa. Corazón de tamaño normal. No se observa derrame pericárdico. Grandes vasos mediastínicos de trayecto y calibre normales. No se observan linfonodos mediastínicos aumentados de tamaño. Linfonodos calcificados paratraqueales derechos. No se observa derrame pleural Esqueleto torácico sin lesiones destructivas.
Impresión: Examen sin evidencias de diseminación intratorácica de primario conocido.